Tomografía computada de tórax

Descripción de hallazgos:
Árbol traqueobronquial principal permeable. Parénquima pulmonar sin imágenes de condensación. No se observa nódulos pulmonares mayores de 4 mm. Superficies pleurales y pericardio sin alteraciones. Corazón de tamaño normal. Grandes vasos mediastínicos de calibre y trayecto normales. No se observa linfonodos mediastínicos aumentados de tamaño. Esqueleto torácico sin alteraciones. Hernia hiatal por deslizamiento

Impresión:
No se observa signos de diseminación. Hernia hiatal por deslizamiento.